Descripción de hallazgos:
Árbol traqueo-bronquial principal permeable. No se identifica focos de condensación. Nódulos sólidos ovalados distribuidos de manera aleatoria de hasta 6 mm, de bordes bien definidos, sin calcificaciones en su espesor. Superficies pleurales y pericardio sin alteraciones. Corazón de tamaño normal. Ateromatosis coronaria. Grandes vasos mediastínicos de trayecto y calibre conservado. Calcificaciones parietales del arco aórtico, aorta descendente y vasos supraaórticos. Várices periesofágicas. Ocupación del segmento torácico de la vena cava inferior por tejido tumoral, hasta el nivel de su desembocadura en la aurícula derecha, también hay paso tumoral a través de venas subfrénicas y de la várices periesofágicas al tórax, aparente infiltración de la porción anteromedial del diafragma por la masa tumoral hepática. Dilataciones y trayectos serpiginosos de vasos en el tercio distal del esófago. Algunos linfonodos aumentados de tamaño, paracardíacos derechos y paraesofágicos inferiores hasta 16 mm. Esqueleto torácico sin lesiones óseas de aspecto agresivo.

Impresión:
Nódulos pulmonares bilaterales, que pueden corresponder a implantes secundarios. Trombosis tumoral de vena cava inferior, venas frénicas y de varices esofágicas y aparente infiltración diafragmática derecha. Varices periesofágicas. Adenopatías mediastínicas. Ateromatosis aortocoronaria.